Tomografía computada de tórax

Descripción de hallazgos:
Árbol tráqueo-bronquial principal permeable. Progresión de las opacidades en vidrio esmerilado homogéneo asociado a opacidades reticulares y bronquiectasias con bronquiolectasias por tracción, de predominio basal. Ha aparecido panalización en las zonas medias y bases pulmonares. Enfisema paraseptal en la región superiores de leve mayor cuantía que en estudio anterior. Múltiples nódulos pulmonares sólidos en el pulmón derecho, de hasta 7mm, que no han variado respecto al estudio previo, algunos han desaparecido debido a la distorsión de la arquitectura pulmonar. Múltiples micronódulos calcificados bilaterales de predominio basal y periférico. Finas bandas pleuro parenquimatosas. Corazón de tamaño normal. Calcificación en la válvula aórtica. Pericardio sin alteraciones. Grandes vasos mediastínicos de trayecto y calibre normales. El tronco de la arteria pulmonar mide 28mm. Ateromatosis aórtica. Adenopatía subcarinal de hasta 13mm. Dilatación esofágica de hasta 40mm en su eje mayor a nivel inferior.

Impresión:
Progresión de enfermedad pulmonar difusa, con mayor fibrosis. Patrón compatible con NSIP fibrosa. Enfisema pulmonar. Nódulos pulmonares sin cambios. Dilatación esofágica.